Descripción de hallazgos:
Vía aérea principal permeable. No se observa imágenes de condensación. Nódulo sólido subpleural de 6 mm. en segmento basal posterior del lóbulo inferior derecho (imagen 171). Nódulo en vidrio esmerilado de 5 mm en el segmemto posterior del lóbulo superior derecho (imagen 86). No se observa derrame pleural ni neumotórax. Grandes vasos mediastínicos de trayecto y calibe normales. Corazón de tamaño normal. Linfonodos mediastínicos e hiliares de tamaño normal. Múltiples imágenes focales hipodensas hepáticas, la mayor de ellas a izquierda de 33 mm. de aspecto quístico. Nódulo sólido suprarrenal izquierdo. Pequeña hernia hiatal por deslizamiento.

Impresión diagnóstica:
Nódulos pulmonares de naturaleza indeterminada. Lsiones focales hepáticas hipodensas posiblemente quísticas. Nódulo sólido suprarrenal izquierdo de naturaleza indeterminada. Pequeña hernia hiatal por deslizamiento.